Informe de TC de tórax
Hallazgos: Árbol tráqueo-bronquial principal permeable. Grandes vasos mediastínicos de trayecto y calibre normal. Calcificaciones parietales aórticas y coronarias. Áreas de panalización de predominio bibasal asociado a bronquiectasias por tracción, con aumento de densidad difusa septal y paraseptal mayor que en examen previo, lo que pudiese estar en el contexto de un proceso agudo sobreagregado. Enfisema paraseptal y centrolobulillar de predominio en lóbulos superiores. Nódulo de 2 mm en segmento superior de LII, sin cambios. Leve derrame pleural basal. No se observa linfonodos mediastínicos aumentados de tamaño. Corazón de tamaño aumentado.
Impresión: Enfermedad pulmonar difusa, con elementos de fibrosis, que puede corresponder a UIP o NSIP fibrosa, que en comparación con examen previo disponible presenta marcado egrosamiento septal bibasal, hallazgo que puede corresponder a proceso agudo sobreagregado. Signos de enfisema pulmonar. Leve derrame pleural basal. Nódulo pulmonar de naturaleza indeterminada, sin variación. Cardiomegalia.